Hallazgos:
Examen limitado por artefactos de movimiento, con buena opacificación de la arteria pulmonar y sus ramas. No se observan defectos de llene endovasculares en el árbol arterial pulmonar compatibles con trombos. Tronco de la arteria pulmonar de 21 mm de diámetro. Relación VD/VI < 1. Ambos valores en rango normal. Existe cierto grado de reflujo del medio de contraste hasta la porción proximal de las venas suprahepáticas. Grandes vasos mediastínicos sin alteraciones. Corazón de tamaño normal. Superficies pleurales y pericardio sin alteraciones. Se ha resuelto la oclusión del bronquio fuente derecho y en bronquios lobares del LID y LM. Han disminuído de tamaño la condensación y atelectasia del segmento superior y basal posterior del lóbulo inferior derecho y basal posterior del LII.

Impresión:
Examen sin evidencias de tromboembolismo pulmonar. Condensación atelectásica bibasal mayor a derecha, en disminución.